TC DE TÓRAX
HALLAZGOS: Vía aérea principal permeable. No se observan imágenes de condensación. Opacidades reticulares pulmonares bilaterales de predominio periférico, asociadas a bronquiolectasias por tracción, con un leve gradiente cráneo caudal. También se observa áreas de atrapamiento aéreo bilaterales, algunos focos de vidrio esmerilado en los lóbulos inferiores y tenues densidades centrolobulillares en los lóbulos superiores. No se observa panalización como rasgo predominante. Algunos nódulos pulmonares bilaterales, el mayor de 5 mm paracisural izquierdo. No se observa derrame pleural ni neumotórax. Grandes vasos mediastínicos de trayecto y calibre normales. Corazón de tamaño normal. Dispositivo marcapaso que produce marcado artefacto, lo que degrada la calidad de la imagen, con electrodos situados en aurícula y ventrículo derechos. Linfonodos mediastínicos de tamaño normal.
IMPRESIÓN DIAGNÓSTICA: Enfermedad pulmonar difusa con elementos de fibrosis, con patrón inconsistente con UIP. Considerar entre las posibilidades diagnosticas neumonitis por hipersensibilidad. Pequeños nódulos pulmonares bilaterales de naturaleza indeterminada.